Hallazgos:
Se obtuvo representación adecuada del territorio de la arteria pulmonar y sus ramas intrapulmonares, demostrando que el tronco de la arteria pulmonar es de calibre normal (20 mm), y se encuentra permeable al igual que las ramas intrapulmonares, no demostrando imagen sugerente de algún trombo. Aorta torácica de calibre normal, no hay dilatación de arterias bronquiales. Corazón de tamaño normal, sin dilatación del ventrículo derecho. Vía aérea central permeable. Parénquima pulmonar adecuadamente expandido, sin imagen sugerente de infarto, masas ni nódulos pulmonares. No hay derrame pleural ni pericárdico. Esófago torácico de características normales. Se observa remanente tímico de tamaño normal para la edad

Impresión:
Sin evidencias de tromboembolismo pulmonar actual.